TC de tórax
Hallazgos: Persiste el foco de condensación en el lóbulo medio cavitado. La cavitación mide 3.5 cm de diámetro. Persiste también la condensación en el lóbulo inferior derecho que ha disminuido de densidad y levemente en extensión al compara con estudio anterior. Leve derrame pleural derecho, tabicado en la región medial, adyacente a la región de los cuerpos vertebrales. El área donde se encontraba el tubo de drenaje pleural hay escaso derrame. Corazón y grandes vasos sin variaciones. Linfonodos hiliares y mediastínicos levemente aumentados de tamaño.
Impresión: Leve disminución de la condensación pulmonar derecha. Neumonia cavitada en el lóbulo medio. Leve derrame pleural derecho con un lóculo en la región medial de este hemitórax, sin variaciones significativas al comparar con estudio previo.